INFORME DE TC DE TÓRAX
DESCRIPCIÓN DE HALLAZGOS: Árbol traqueo-bronquial principal permeable. Pulmones adecuadamente insuflados. Algunas opacidades centrolobulillares en el segmento basal posterior del LII. Incipiente fibrosis peri-osteofitaria basal derecha. Nódulo solido de 5 mm en el segmento basal posterior - lateral del LID (im 88). Otro nódulo alargado de 5 mm en el segmento lateral del LM (im 78). Nódulo sólido de 6 mm en el segmento basal posterior del LII (im 100). Superficies pleurales y pericardio sin alteraciones. No se observa derrame pleural. Corazón de tamaño normal. Aorta y arteria pulmonar de calibre normal. Escasas placas parietales calcificadas aorticas. No se observa adenopatías mediastínicas ni hiliares. Linfonodo retrocrural izquierdo de 4 mm. Focos escleróticos en la 5a y 6a costillas derechas, de aspecto no agresivo. Fusión incompleta de la 1a y 2a costilla izquierdas, como variante constitucional.
IMPRESIÓN: Nódulos pulmonares bilaterales, de naturaleza indeterminada. Linfonodo retrocrural izquierdo levemente aumentado de tamaño. Escasas opacidades centrolobulillares del LII, inespecificas, posiblemente inflamatorias. Ateromatosis aortica leve.